Tomografía computada de tórax
Descripción de hallazgos: Se logra adecuada opacicificacion de la aorta, no identificando flap de diseccion ni hematoma mural. Árbol tráqueo-bronquial principal permeable. Grandes vasos mediastínicos de trayecto y calibre normal. Pulmones bien insuflados. Se identifica tres nódulos pulmonares mal delimitados: LOBULO SEGMENTO TIPO MM LSD apical Solido necrotico 16 LII superior Solido necrotico 15 LII posterior Solido necrotico 15 Derrame pleural laminar izquierdo asociado a fenómenos atelectasicos basales. No se observa linfonodos mediastínicos aumentados de tamaño. Corazón de tamaño conservado. Arteria pulmonar y sus ramas permeables. En cortes abdominales altos destacan 2 cálculos caliciliares a izquierda y uno a derecha.
Impresión: Examen sin evidencias de síndrome aortico agudo ni tromboembolismo. Nódulos pulmonares bilaterales que plantean origen infeccioso, menos probablemente implantes secundarios. Leve derrame pleural izquierdo.